Descripción de hallazgos: Árbol traqueo-bronquial principal permeable. Vidrio esmerilado parchado, de distribución subpleural, asociado a retículo intralobulillar de predominio bibasal y bronquiectasias-bronquiolectasias por tracción a este nivel. Enfisema panlobulillar y paraseptal de predominio en LM, língula y lóbulos inferiores que ha progresado al comparar con el examen anterior. Disminución difusa de la densidad y vascularización en el lóbulo medio. No se observan imágenes de condensación ni nódulos mayores de 5 mm. Superficies pleurales y pericardio sin alteraciones. Corazón de tamaño normal. Grandes vasos mediastínicos de trayecto y calibre normales. No se observan linfonodos mediastínicos aumentados de tamaño. Esqueleto torácico sin lesiones. Hernia gastroesofágica. Presencia de líquido paraesofágico derecho, alcanzando el bolsillo mayor 48 x 33 x 86 mm.
Impresión: Focos de vidrio esmerilado y enfisema pulmonar que pudiesen estar en contexto de una enfermedad de Berger. Hernia hiatal.